Tomografía computada de tórax

Hallazgos:
Árbol traqueo-bronquial principal permeable. Pulmones sin imágenes de condensación ni nódulos mayores de 5 mm. Superficies pleurales y pericardio sin alteraciones. Corazón de tamaño normal. Grandes vasos mediastínicos de calibre y trayecto conservados. No se observa linfonodos mediastínicos aumentados de tamaño. Ha desaparecido la adenopatía hiliar derecha. Esqueleto torácico sin lesiones destructivas o infiltrativas evidentes. Reservorio de quimioterapia pectoral derecho con catéter cuyo extremo distal se ubica en vena cava superior.

Impresión:
Examen sin evidencias de diseminación torácica.